INFORME DE TC DE TÓRAX
HALLAZGOS: Árbol tráqueo-bronquial principal permeable. No se observan focos de condensación. Opacidades reticulares de distribución periférica y de predominio en lóbulos inferiores sin cambios. Bronquiolectasias por tracción sin cambios. Disminución del vidrio esmerilado en la regiones basales en relacionada las áreas de mayor reticulado como también en la regiones superiores. No se observa panalización. Nódulos pulmonares de hasta 8 mm, sin variaciones. No se observa derrame pleural ni pericardico. Corazón levemente aumentado de tamaño. Calcificaciones en arterias coronarias. Tronco de la arteria pulmonar aumentada de calibre, mide 36 mm Aorta de calibre normal, con calcificaciones parietales. No se observan linfonodos mediastínicos ni hiliares mayores a 10 mm. Pequeña hernia hiatal por deslizamiento. Hernia diafragmática posterior con contenido adiposo. Esqueleto torácico sin lesiones destructivas. Espondilosis y cambios degenerativos multisegmentarios.
IMPRESIÓN: Enfermedad pulmonar intersticial con disminución significativa del compromiso pulmonar al comparar con estudio anterior. Plantea la posibilidad de una neumonitis por hipersensibilidad vs NSIP de predominio celular. Nódulos pulmonares bilaterales de naturaleza indeterminada, sin cambios. Resto del estudio sin cambios significativos.